Hallazgos: Tráquea y bronquios principales permeables, con algunos defectos de llene que impresionan secreciones. Engrosamiento de las paredes bronquiales de manera difusa, con impactación mucosa de bronquios subsegmentarios. Bronquiectasias cilíndricas en lóbulo medio y língula. Pulmones hiperinsuflados. No observo imágenes de condensación. Pequeños nódulos de 3 mm o menos sin cambios al comparar con examen previo. Pequeños granulomas calcificados. Extenso enfisema paraseptal y centrolobulillar, predominantemente en lóbulos superiores. Superficies pleurales lisas, sin derrame. Grandes vasos mediastínicos de trayecto y calibre conservado. Corazón de tamaño normal. Pericardio sin alteraciones. No observo linfonodos mediastínicos ni hiliares mayores de 10 mm.
Impresión: Signos inflamatorios bronquiales. Enfisema paraseptal y centrolobulillar moderado. Bronquiectasias en el lóbulo medio y língula. Pequeños nódulos pulmonares sin cambios.